Informe de TC de tórax
Hallazgos: Aorta torácica de calibre y trayecto conservados en todos sus segmentos. Medidas de la aorta: Segmento Medida (mm) Anillo valvular aórtico 17 Porción sinusal 26 Unión sino-tubular 24 Aorta ascendente proximal 28 Aorta ascendente distal 31 Arco aórtico transverso 25 Arco aórtico distal 24 Istmo 23 Aorta descendente 19 Aorta infradiafragmática 19 Aorta a la altura del tronco celíaco 18 Aorta a la altura de la arteria mesentérica superior 17 Aorta a la altura de las arterias renales 17 Aorta infrarrenal 16 Tronco de la arteria pulmonar de 26 mm de diámetro. Corazón de tamaño normal. Linfonodos mediastínicos de tamaño normal. Superficies pleurales y pericardio sin alteraciones. Árbol traqueo-bronquial principal permeable. Bronquiectasias y bronquiolectasias por tracción en el segmento lingular superior y anteromedial del lóbulo inferior izquierdo. No se observan imágenes de condensación. Nódulo sólido de 6 mm en el segmento lateral del lóbulo medio (imagen 152). Y pequeño nódulo subsólido de 4 mm en el segmento basal posterior del lóbulo inferior izquierdo. Algunos linfonodos cisurales y subpleurales derecho. Tenue vidrio esmerilado bibasal, reflejando cambios hipoventilatorios. Esqueleto torácico sin lesiones.
Impresión diagnóstica: Bronquiectasias y bronquiolectasias por tracción en el segmento lingular superior y anteromedial del lóbulo inferior izquierdo. Nódulo pulmonar derecho. Se sugiere controlar en 6-12 meses.